Descripción de hallazgos:
Árbol traqueo-bronquial principal permeable. Algunas secreciones traqueales. No se observa imágenes de condensación ni nódulos. Mínimo neumotórax izquierdo, en regresión. Atelectasia parcial de lóbulos inferiores. Moderado derrame pleural bilateral, con densidad líquida, sin signos de loculación. Tubo de drenaje pleural izquierdo con extremo distal en el aspecto anteroinferior del espacio pleural, sin acodaduras. Líquido pericárdico laminar. Corazón de tamaño normal. No hay representación de la vena yugular interna derecha, como signo de trombosis crónica. En su porción más craneal evaluable se observa una imagen hipodensa endoluminal compatible con trombo. Restantes vasos mediastínicos de trayecto y calibre normales. Placas ateroma parcialmente calcificadas del arco aórtico. Discreta dilatación de arterias bronquiales derechas. No se observa linfonodos mediastínicos aumentados de tamaño. Linfonodos cervicales inferiores derechos levemente aumentados de tamaño hasta 11 mm. Esqueleto torácico sin lesiones de aspecto agresivo. Espondilosis dorsal. Cambios postquirúrgicos con esófago -entero anastomosis sin colecciones vecinas. Sonda enteral con extremo distal a nivel del cardias. Catéter yugular izquierdo con extremo distal en vena cava superior.

Impresión diagnóstica:
Moderado derrame pleural bilateral con atelectasias bilaterales. Mínimo neumotórax izquierdo. Ateromatosis aórtica. Signos de trombosis venosa crónica yugular interna derecha, con trombosis reciente proximal sobreagregada. Pequeñas adenopatías cervicales inferiores derechas.